Descripción de hallazgos:
Tráquea y bronquios principales permeables. No se observan imágenes de condensación ni nódulos pulmonares sospechosos. Superficies pleurales sin alteraciones. No se observa derrame pleural. Corazón de tamaño normal, no se identifica derrame pericardico. Grandes vasos mediastínicos de trayecto y calibre normales. No se identifican adenpatías mediastínicas ni axilares. Esqueleto torácico sin lesiones traumáticas ni infiltrativas evidentes.

Impresión:
Examen sin hallazgos patológicos.